Informe de TC de tórax
Hallazgos: Vía aérea principal permeable. Pulmones sin imágenes de condensación. No se observa nódulos pulmonares sospechosos. Corazón de tamaño normal. Calcificaciones pariétales coronarias. Grandes vasos mediastínicos de calibre y trayecto normales. Ateromatosis aórtica. No se observa linfonodos mediastínicos aumentados de tamaño. Esqueleto torácico sin lesiones infiltrativas. Secuela de fractura del octavo arco costal posterior izquierdo. Signos de daño hepático crónico. Quiste simple renal derecho de 20 mm Pequeñas hernias diafragmáticas posteriores con contenido adiposo pequeña hernia hiatal por deslizamiento. Estructuras vasculares prominentes periesofágicas distales, posiblemente en contexto de hipertensión portal.
Impresión: Ateromatosis aórtica y coronaria.